TOMOGRAFÍA COMPUTADA DE TÓRAX
DESCRIPCIÓN DE HALLAZGOS: Venas yugulares internas de calibre disminuido de forma bilateral, con signos de trombosis crónica. Venas subclavia derecha con un segmento de calibre filiforme. Vena subclavia izquierda normal. Tronco braquiocefálico izquierdo de calibre disminuido en el tercio medio. Estenosis del tronco venoso braquiocefálico derecho. Vena cava superior permeable, de buen calibre con un trombo periférico en su trayecto. Vasos arteriales supraaórticos permeables, con tenue ateromatosis cálcica. Aorta de calibre y trayecto conservados, con algunas placas ateromatosas calcificadas en el arco y aorta descendente. Tronco de la arteria pulmonar de 28 mm de diámetro. Cámaras cardiacas de tamaño conservado, con relación VD/VI < 1. Algunas calcificaciones coronarias. Pericardio sin alteraciones. Vía aérea principal permeable. Atelectasia parcial en el lóbulo superior derecho. No se observan focos de condensación ni nódulos sospechosos. Tenue retículo periférico en las porciones declive, con algunos parches de vidrio esmerilado. Bandas atelectásicas en la base izquierda. No se observa derrame pleural. Adenopatías mediastínicas calcificadas. Lesión en el cuadrante inferior interno de la mama derecha, con componente lipomatoso. Esqueleto torácico sin evidencia de lesiones traumáticas recientes ni destructivas. Circulación venosa colateral en la pared torácica y cadenas mamarias y sistema ácigos.
IMPRESIÓN: Estenosis de accesos venosos yugulares interno bilateral, subclavio derecho y troncos braquiocefálicos. Ateromatosis aortocoronaria y de vasos supraaórticos. Lesión mamaria derecha que podría corresponder a un foco de necrosis grasa.